HALLAZGOS:
Árbol tráqueo-bronquial principal de calibre normal y permeable. Pulmones poco insuflados, sin condensación. Engrosamiento septales interlobulillares y escaso retículo intralobulillar bibasal. No hay derrame pleural ni neumotórax. Aorta toráxica, troncos arteriales supra aorticos y arteria pulmonar de calibre normales y permeables. Corazón de tamaño normal, sin derrame pericardico. No se observa linfonodos mediastínicos mayores a 10 mm.

IMPRESIÓN:
Signos involutivos pulmonares bibasales acordes a la edad del paciente.